Hallazgos: Árbol tráqueo-bronquial principal permeable. Pulmones adecuadamente insuflados, sin focos de condensación. No han aparecido nódulos pulmonares de aspecto sospechoso. Nódulo poligonal subpleural de 3 mm en el segmento superior del LID (imagen 134 con las características de linfonodo intrapulmonar, sin cambios. Nódulo con patrón de calcificación benigna adosado a la cisura menor. No se observa derrame pleural ni neumotórax. Corazón de tamaño normal, sin derrame pericárdico. Grandes vasos mediastínicos de trayecto y calibre conservados. Escasa placas ateromatosas hipodensas aórticas. No se observan adenopatías mediastínicas. Reservorio de quimioterapia en la región pectoral izquierda, con extremo del catéter en vena cava superior. Compromiso osteoblástico difuso de similares características respecto a estudios previos, sin fracturas evidentes. Prótesis mamarias, la izquierda con aumento de atenuación del tejido adiposo periprotésico y con contenido hipodenso en su aspecto medial, sin cambios respecto a estudio previo. Nódulos tiroideos bilaterales.
Impresión: Compromiso osteoblástico difuso, estable. Leve ateromatosis aórtica. Nódulos tiroideos sin cambios.